Hallazgos: Defecto de llene en el rama segmentaria para el segmento basal posterior derecho, compatible con trombo. No se observan otros defectos de llene en el árbol arterial pulmonar compatibles con trombos. Tronco de la arteria pulmonar de diámetro normal, mide 27 mm de diámetro. Cámaras cardiacas de tamaño conservado, con relación VD/VI menor a 1. Calcificaciones en vasos coronarios. Signos de trombosis crónica de la vena yugular derecha .Defecto de llene de la vena braquiocefálica que se extiende hacia vena cava superior y se insinúa en aurícula derecha, compatible con trombosis de aspecto reciente. Circulación venosa colateral en el hemitórax derecho. Aorta de calibre conservado con placas ateromatosas mixtas, sin determinar estenosis significativa. No se observan linfonodos mediastínicos mayores de 10 mm . Pericardio sin alteraciones. No se observa derrame pleural. Árbol traqueo-bronquial principal permeable. Pequeñas atelectasias lineales basales bilaterales de predominio a derecha, posiblemente por decúbito. No se observan imágenes de condensación ni nódulos sospechosos. Esqueleto torácico sin lesiones de aspecto agresivo. Aumento de atenuación del tejido celular subcutáneo de la pared torácica superior derecha, de aspecto edematoso. En cortes visibles de abdomen se observan la vesícula parcialmente distendida con múltiples cálculos calcificados y menor grosor parenquimatoso renal bilateral en sus segmentos visibles.
Impresión: Tromboembolismo pulmonar en la rama para el segmento basal posterior, sin signos de sobrecarga del ventrículo derecho. Trombosis de la vena braquiocefálica derecha, vena cava superior, insinuándose en aurícula derecha. Trombosis de la vena yugular derecha, de aspecto crónico. Ateromatosis aortica mixta. Ateromatosis coronaria. Colelitiasis.